Informe de TC de tórax
Hallazgos: Tronco de la arteria pulmonar dilatado (3,4 cm). No se observa defecto de llene sugerente de trombo. Cámaras cardiacas de tamaño normal. Relación VD/VI menor a 1. Árbol tráqueo-bronquial principal permeable. Derrame pleural izquierdo. Bandas atelectasicas en la base pulmonar izquierda. No se observa linfonodos mediastínicos aumentados de tamaño.
Impresión diagnóstica: Examen negativo para tromboembolismo pulmonar.